HALLAZGOS:
Artefacto de movimiento lo que disminuye la calidad de la imagen. Tronco de arteria pulmonar de adecuado calibre y permeable al igual que su rama derecha e izquierda. Defecto de llene en rama subsegmentaria del lobulo superior derecho. Aorta de calibre conservado y permeable al igual que sus ramas supra aórticas. Traquea y bronquios principales de calibre conservado y permeables. Cavidades cardíacas de tamaño normal. Parénquima pulmonar de adecuada transparencia. Atelectasias de los segmentos basales posteriores bilateral. No se observa focos de condensación. No se observa derrame pleural ni neumotórax. Sonda enteral con su extremo distal en estómago.

IMPRESIÓN:
Defecto de llene en rama subsegmentaria superior derecha compatible con TEP Atelectasias pasivas basales bilaterales.